Informe de TC de tórax
Hallazgos: Árbol traqueo-bronquial principal permeable. Opacidad nodular en vidrio esmerilado aislada de aproximadamente 8 mm, asociada a pequeña imagen quística adyacente, ubicada en el segmento superior de la língula (imagen 185). Quiste aéreo pulmonar de 9 mm en el segmento anterior del lóbulo superior derecho. No se observan imágenes de condensación ni nódulos de aspecto sospechosos. Nódulos subpleurales sólidos y poligonales, adyacentes a la cisura mayor derecha (imágenes 191 y 192), menores de 6 mm, con características de linfonodos intrapulmonares. Superficies pleurales y pericardio sin alteraciones. Corazón de tamaño normal. Calcificaciones coronarias. Grandes vasos mediastínicos de trayecto y calibre normales. Tronco de la arteria pulmonar mide 27 mm. Leve ateromatosis parcialmente calcificada del arco aórtico y troncos supraáorticos. No se observan linfonodos mediastínicos aumentados de tamaño. Aumento difuso y generalizado de la densidad ósea, de aspecto moteado, que compromete cuerpos vertebrales, esternón, arcos costales y cintura escapular. No se observa lesiones traumáticas. Cambios degenerativos multisegmentarios de columna cérvico-dorsal.
Impresión: Pequeña opacidad en vidrio esmerilado lingular aislada, de aspecto inflamatorio-infeccioso. Se sugiere controlar. Ateromatosis aortocoronaria y de troncos supraaórticos. Osteoesclerosis difusa concordante con diagnóstico de referencia.